Informe de TC de tórax
Antecedentes clínicos de Obs neo oculto. Hallazgos. Tráquea y bronquios de calibre normal, permeables. Granuloma calcificado de hasta 4 mm en ambos lóbulos inferiores y lóbulo superior derecho. Nodulo supbpleural de 4 mm en el lobulo inferior izquierdo con caracteristicas de linfonodo intrapulmonar. Corazón de tamaño normal. Arteria pulmonar de calibre conservado. Aorta de calibre normal, levemente elongada, con placa ateroma calcificada las paredes. Vena cava superior sin alteraciones. Leve ateromatosis cálcica en origen de tronco vasculares supraaórticos. No se identifican adenopatías hiliares ni mediastinicas. Imagen seudonodular mamaria derecha de 13 mm no caracterizable en el presente estudio. No se identifican lesiones óseas destructivas. Leves cambios degenerativos de la columna dorsal. Hemangioma en cuerpo vertebral de T11.
Impresión: Ateromatosis aórtica. Imagen seudonodular mamaria derecha que se sugiere evaluar dirigidamente.